TC DE TÓRAX
DESCRIPCIÓN DE HALLAZGOS: Árbol traqueo-bronquial principal permeable. Bronquiectasias bilaterales de predominio cilíndricas, más evidentes en lóbulos inferiores. No se observa imágenes de condensación. No han aparecido nódulos pulmonares sospechosos. Mínimo enfisema paraseptal. Fina banda atelectásica lingular. Superficies pleurales y pericárdica sin alteraciones. Corazón de tamaño normal. Leve cantidad de líquido pericárdico, sin cambios. Dilatación del arco aórtico y de la aorta descendente, que mide hasta 35 mm de diámetro, asociado a placas de ateroma parcialmente calcificadas, alguna de las cuales presentan superficie irregular. Ateromatosis coronaria. Resto de los grandes vasos mediastínicos de calibre normal. No se observa linfonodos mediastínicos mayores a 10 mm, de linfonodo retrotraqueal no presenta variaciones. Esqueleto torácico sin lesiones destructivas ni infiltrativas evidentes. Pequeña hernia hiatal por deslizamiento.
IMPRESIÓN: Control cáncer de colon sin signos de diseminación torácica. Estudio sin cambios significativos.